Tomografía computada de tórax
Hallazgos: El tronco de la arteria pulmonar se observa de calibre normal. Se obtiene contraste adecuado de la arteria pulmonar y sus ramas. No se observa defecto de llene sugerente de trombos. Cámaras cardiacas de tamaño normal. Relación VD- VI menor a 1. Pequeños focos de condensación lobulillares en el lóbulo superior derecho compatible con focos infecciosos. Imágenes similares se observan en el segmento superior del lóbulo inferior derecho. Finas bandas atelectásicas en el lóbulos inferiores. Dudoso engrosamiento parietal del esófago en su tercio medio y distal.